Informe de TC de tórax
Hallazgos: Examen técnicamente adecuado, con buena opacificación de la arteria pulmonar y sus ramas. No se observa defectos de llene en el árbol arterial pulmonar compatibles con trombos. Cámaras cardiacas aumentadas de tamaño de forma global, con relación VD/VI < 1. Tronco de la arteria pulmonar mide 31 mm. Aorta ascendente mide 4 cm, aorta descendente dilatada y de trayecto tortuoso, mide hasta 5,5 cm. Ateromatosis cálcica aortica. No se observan linfonodos mediastínicos aumentados de tamaño. Derrame pleural bilateral leve. Atelectasia basal izquierda, y atelectasias subsegmentarias del LM. Árbol traqueo-bronquial principal permeable. No se observa imágenes de condensación. Nódulo sólido de 4 mm en el segmento superior del lóbulo inferior derecho. (Imagen 147). Esqueleto torácico sin lesiones traumáticas ni infiltrativas evidentes. Espondilosis y aumento de cifosis dorsal.
Impresión diagnóstica: Examen sin evidencias de tromboembolismo pulmonar. Aneurisma aorta torácica descendente. Derrame pleural bilateral leve, atelectasias basales. Cardiomegalia. Nódulo pulmonar de carácter indeterminado.